Informe de TC de tórax
Hallazgos: Árbol tráqueo-bronquial principal permeable. Nódulo de 3 mm en segmento apical del LSD (ya presente en angiotac del año 2009). Grandes vasos mediastínicos de trayecto y calibre normal. Cambios postquirurgicos de cirugía de revascularización miocárdica. Pulmones bien insuflados, finas bandas parenquimatosas en lóbulos inferiores, atelectásicas. Enfisema leve en lóbulos superiores. No se observa derrame pleural. No se observa linfonodos mediastínicos aumentados de tamaño. Corazón de tamaño normal. Dilatación del esófago toráxico, cambios postquirurgicos en el cardias.
Impresión: Nódulo pulmonar benigno del LSD. No observo evidencia de diseminación neoplásica al tórax.